Informe de TC de tórax
Descripción de hallazgos: Aorta torácica elongada, de calibre conservado en todos sus segmentos. Medidas de la aorta: Segmento Medida (mm) Anillo valvular aórtico 24 mm x 24 mm Porción sinusal 34 mm Unión sino-tubular 31 mm Aorta ascendente proximal 36 mm Aorta ascendente distal 37 mm Arco aórtico 26 mm Aorta descendente 24 mm Aorta infradiafragmática 22 mm La válvula aórtica es funcionalmente bicúspide, con engrosamiento y marcada calcificación de sus velos. Tronco de la arteria pulmonar de 22 mm de diámetro. Corazón de tamaño normal. No se observa adenopatías hiliares ni mediastínicas. Superficies pleurales y pericardio sin alteraciones. Árbol traqueo-bronquial principal permeable. Pulmones adecuadamente insuflados, sin imágenes de condensación ni nódulos mayores de 5 mm. Aumento del tamaño tiroideo. Esqueleto torácico sin lesiones óseas traumáticas ni destructivas.
Impresión: Estudio preoperatorio de valvulopatía aórtica, según lo descrito. Aumento del tamaño tiroideo.